TC DE TÓRAX
HALLAZGOS: Por condiciones del paciente se obtiene opacificación subóptima de las ramas de la arteria pulmonar. En este contexto no identifico defectos de llene en el tronco de la arteria pulmonar, en ramas principales ni en ramas segmentarias evaluables que sugieran trombos. Corazón de tamaño normal con posible engrosamiento parietal del VI. Leve derrame pericárdico, sin cambios. Grandes vasos mediastínicos de calibre normal. Tronco de la arteria pulmonar mide 22 mm. Vía aérea central principal permeable. Disminución de la condensación panlobar del lóbulo medio y de los focos del lóbulo inferior derecho. Las áreas de condensación del lóbulo inferior izquierdo persisten de similar extensión y densidad. Han aumentado en número y densidad los focos de condensación parcheados bilaterales y de morfología redondeada de los lóbulos superiores y de la língula. Leve cantidad de líquido pleural derecho. Aumento de tamaño de los linfonodos mediastínicos y de las adenopatías paratraqueales e hiliares bilaterales, que miden hasta 16mm. Resto sin cambios.
IMPRESIÓN DIAGNÓSTICA: Estudio subóptimo para tromboembolismo pulmonar, en este contexto no se identifican defectos de llene categóricos. Han aumentado en número y densidad los focos de condensación en lóbulos superiores y língula. Ha disminuido el compromiso condensante en lóbulos medio e inferior derecho. Adenopatías mediastínicas e hiliares, reactivas. Leve derrame pleural izquierdo y pericárdico. Posible hipertrofia ventricular izquierda.